INFORME DE TC DE TÓRAX
DESCRIPCIÓN DE HALLAZGOS: Extenso derrame pleural derecho, con discreto engrosamiento irregular de la pleura parietal y realce con medio de contraste. Patrón micronodular de distribución perilinfática en ambos campos pulmonares. Nódulo densamente calcificado en el segmento apical del lóbulo superior derecho de aproximadamente 2.7 cm. de diámetro. Banda atelectásica en el segmento lateral del lóbulo medio. Aumento de grosor de las paredes bronquiales. Disminución de calibre de ambos bronquios lobares superiores, bronquios interlobares y particularmente bronquio de língula y lóbulo medio. Este último se observa parcialmente comprimido por un linfonodo hiliar calcificado. El nódulo sólido del segmento lingular superior y su nódulo satélite han desaparecido. Nódulo calcificado en el segmento superior del lóbulo inferior derecho. Cámaras cardíacas de tamaño dentro de rangos normales. Derrame pericárdico laminar. Linfonodos mediastínicos aumentados de tamaño, sin cambios significativos con respecto a examen previo.
IMPRESIÓN: Adenopatías mediastínicas y patrón pulmonar micronodular peri linfático. Si existe antecedente de exposición, estas imágenes son compatibles con una silicosis. Nódulos calcificados de aspecto residual. Derrame pleural derecho con imágenes de engrosamiento de la pleura parietal ¿TBC? ¿metàstasis?